TC de tórax

Hallazgos:
Examen técnicamente adecuado, con buena opacificación de la arteria pulmonar y sus ramas. Pequeño defecto de llene en la rama para el segmento superior del lóbulo inferior izquierdo compatible con trombo. Tronco de arteria pulmonar de 22 mm de diámetro. Cámaras cardíacas de tamaño conservado, con relación VD/VI menor a 1. Grandes vasos mediastínicos sin alteraciones. No se identifican adenopatías mediastínicas. Árbol traqueo-bronquial principal permeable. Opacidades en vidrio esmerilado parcheadas de predominio periférico bilateral. Condensación- atelectasia en la língula y en segmento basal posterior del lóbulo inferior derecho. Superficies pleurales y pericardio sin alteraciones. Esqueleto torácico sin lesiones traumáticas ni destructivas.

Impresión:
Defecto de llene sugerente de tromboembolismo pulmonar en la rama para el segmento superior del lóbulo inferior izquierdo. Opacidades parcheadas en vidrio esmerilado y condensaciones bilaterales, periféricas compatibles con neumonía COVID 19.